TC de tórax

Hallazgos:
Adecuada opacificación del tronco de la arteria pulmonar. Este mide 20 mm de diámetro y se encuentra permeable, al igual que sus ramas principales. En el lóbulo medio se observa una masa vascularizada de 7 cm de diámetro mayor, de bordes espiculados, con algunas calcificaciones en su espesor y un foco hipodenso periférico, probablemente un área necrótica, la cual contacta la pared torácica. Esta masa compromete los bronquios y arterias del lóbulo medio, y la vena pulmonar inferior derecha. Cabe consignar que hay extensión hacia la región central del lóbulo superior derecho, donde envuelve una división medial del bronquio del segmento anterior. También se observan opacidades en vidrio esmerilado en su periferia, que puede representar hemorragia. Pequeños nódulos pulmonares bilaterales calcificados en lóbulos superiores e inferiores, de aspecto benigno. Se aprecian áreas de enfisema centrolobulillar difusas. Tenues opacidades lineales en ambos lóbulos superiores, de aspecto secuelar. No se observa derrame pleural. Se observan adenopatías hiliares derechas y mediastínicas subcarinales de hasta 13 mm. Corazón de tamaño normal. Relación VD/VI mayor a 1. Ateromatosis cálcica de la aorta. No se observan masas suprarrenales. Adenopatías del ligamento gastro-hepático, la mayor de 17 mm. Nódulo tiroideo derecho de 9 mm.

Impresión diagnóstica:
Masa pulmonar del lóbulo medio de aspecto neoplásico, con extensión a la región central del lóbulo superior, asociada a trombosis de ramas segmentarias de la arteria pulmonar y amputación de bronquios segmentarios del lóbulo medio, adenopatías hiliares derechas y subcarinales. Signos de sobrecarga del ventrículo derecho. Enfisema centrolobulillar difuso, de leve cuantía. Adenopatías del ligamento gastro-hepático. Nódulo tiroideo derecho que puede ser mejor caracterizado con ultrasonido.